Informe de TC de tórax
Hallazgos: Tráquea y bronquios principales permeables, de calibre conservado. Corazón de tamaño normal. No se identifica derrame pericardico. Aorta y ramas supra aórticas principales de calibre normal. No se observan linfonodos mediatínicos aumentados de tamaño. En el segmento ápico posterior del lóbulo superior izquierdo se identifica áreas de vidrio esmerilado asociado a imágenes densas. Se aprecia mayor retracción y disminución del componente denso. Múltiples pequeños nódulos calcificados distribuidos en forma difusa y bilateral. No se identifica derrame pleural. Engrosamiento y retracción cutánea en relación a la mama izquierda.
Impresión: Examen sin evidencia de compromiso torácico de su enfermedad de base Cambios post radioterapia en lóbulo superior izquierdo. Múltiples pequeños nódulos calcificados bilaterales de aspecto benigno.